DESCRIPCIÓN DE HALLAZGOS:
Aorta torácica permeable, sin flap de disección. Aumento de calibre de la aorta ascendente, hasta 48 mm. Tronco de la arteria pulmonar de calibre normal. Corazón de tamaño conservado, con aumento de grosor de las paredes del ventrículo izquierdo. Prótesis valvular aórtica. Leve dilatación sacular de la pared libre del ventrículo derecho. No se observa trombos intracavitarios. Linfonodos mediastínicos de tamaño normal. Vía aérea principal permeable. No se observa focos de condensación ni nódulos pulmonares sospechosos. No se observa derrame pleural. Alambres de esternotomía continuos.

IMPRESIÓN DIAGNÓSTICA:
Dilatación de aorta ascendente. Hipertrofia ventricular izquierda.